Hallazgos:
Signos de lobectomía superior izquierda. Ha aparecido un nódulo en vidrio esmerilado de 9 mm (imagen 90) en el segmento posterior del lóbulo superior derecho. El resto de los nódulos pulmonares descritos son menores de 4 mm, bilaterales, e impresionan estables. Persiste el enfisema de predominio centrolobulillar bilateral leve. Opacidades en vidrio esmerilado en el segmento apical del LSD sin cambios. No se observa nódulos en superficies pleurales ni pericárdica; no se identifica derrame. Corazón de tamaño conservado. Calcificaciones coronarias. Grandes vasos mediastínicos de trayecto y calibre normales. Ateromatosis parcialmente calcificada de la aorta. No se observa adenopatías mediastínicas o hiliares. Esqueleto torácico sin lesiones destructivas.

Impresión:
Nódulo en vidrio esmerilado de reciente aparición en lóbulo superior derecho, de naturaleza indeterminada. Se sugiere controlar en 6 a 12 meses. Restantes nódulos y opacidades pulmonares sin cambios. Enfisema pulmonar leve. Ateromatosis aórtica y coronaria.